TOMOGRAFÍA COMPUTADA DE TÓRAX

DESCRIPCIÓN DE HALLAZGOS:
Tráquea y bronquios principales permeables. Algunas pequeñas bronquiectasias cilíndricas basales mayores a izquierda. Numerosas opacidades nodulares centrolobulillares en vidrio esmerilado en el segmento posterior del lóbulo superior derecho, en ambos lóbulos inferiores y escasas en lóbulo medio, asociado a engrosamiento difuso de las paredes bronquiales. No se observan focos de condensación ni derrame pleural. Discreto retículo subpleural y tenue vidrio esmerilado hacia el aspecto anterior de ambos lóbulos superiores, inespecífico. Banda atelectásica subsegmentaria basal derecha, asociado a pequeña dilatación bronquial de aspecto cicatricial. Corazón de tamaño normal. Pericardio fino, sin derrame. No se observa derrame pleural. Grandes vasos mediastínicos de calibre normal. Mínimas calcificaciones en arco aórtico y región sinusal. Linfonodos mediastínicos menores a 10 mm. No se observan lesiones óseas infiltrativas ni destructivas en esqueleto torácico. Incidentalmente en porción visible del abdomen se observa un área de engrosamiento peritoneal nodular con una gruesa calcificación en situación subcapsular hepática, divertículos de colon sin signos de complicación y signos de nefropatía crónica.

IMPRESIÓN DIAGNÓSTICA:
Opacidades centrolobulillares en vidrio esmerilado bilaterales asociado a engrosamiento bronquial, de posible origen inflamatorio - Infeccioso. Fina banda atelectásica basal derecha de aspecto cicatricial. Fino retículo subpleural, inespecífico. Ateromatosis aórtica.